Informe de TC de tórax
Descripción de hallazgos: Vía aérea principal permeable. No se observa focos de condensación ni nódulos pulmonares mayores de 4 mm. Atelectasias subsegmentarias bibasales. Pequeño nódulo paracisural derecho de 2 mm, de aspecto no agresivo. No se observa derrame pleural. Grandes vasos mediastínicos permeables y de calibre conservado. Corazón de tamaño normal. No se observa derrame pericárdico. Linfonodos mediastínicos de tamaño normal. Esqueleto torácico sin lesiones destructivas. Hemangioma en cuerpo vertebral dorsal medio.
Impresión: Sin evidencias de diseminación secundaria.